TC de tórax
Descripción de hallazgos: Vía aerea principal permeable. No se observan imágenes de condensación ni nódulos en el parénquima pulmonar. No se observa derrame pleural, superficies pleurales sin alteraciones. Grandes vasos mediastínicos de trayecto y calibre normal. Corazón de tamaño normal. No se observa derrame pericárdico. No se observan linfonodos mediastínicos aumentados de tamaño.
Impresión diagnóstica: Examen sin hallazgos patológicos.